Tomografía computada de tórax
Descripción de hallazgos: Árbol tráqueo-bronquial principal permeable. Grandes vasos mediastínicos de trayecto y calibre normal. Nodulo de 4 mm en el segmento superior del lóbulo inferior derecho sin cambios. Nodulos calcificados de hasta 3 mm de diámetro sin cambios, de aspecto benigno. No se observa derrame pleural. No se observa linfonodos mediastínicos aumentados de tamaño. Corazón de tamaño normal.
Impresión: Examen sin variaciones al comparar con estudios previos